Informe de TC de tórax
Hallazgos: Árbol tráqueo-bronquial principal permeable. Grandes vasos mediastínicos de trayecto y calibre normal. La aorta ascendente mide 31mm, la aorta descendente mide 21.5 mm. El tronco de la arteria pulmonar mide 27 mm. Todos en rango normal. Se observa en forma difusa y bilateral múltiples opacidades en vidrio esmerilado, de predominio subpleural y peribroncovascular, sin gradiente ápico basal, no confluentes. Hacia las bases se evidencia engrosamiento intersticial con patrón reticular y algunas bronquioloectasias por tracción. No se evidencia panalización. No se observa derrame pleural. Adenopatía paratraqueal inferior derecha de 10 mm de diámetro menor. Linfonodos en ventana aorto pulmonar y paracardiacos, de aspecto inespecifico. Corazón de tamaño normal.
Impresión: Hallazgos compatibles con enfermedad pulmonar intersticial cuya distribución es concordante con una neumonia organizada